Informe de TC de tórax

Descripción de hallazgos:
Arbol tráqueo principal permeable. Tubo traqueal a 25 mm de la carina. Catéter subclavio derecho, con extremo distal en aurícula derecha. Sonda enteral con extremo distal en cavidad gástrica. Han aumentado significativamente los focos de relleno alveolar, especialmente en lóbulo superior derecho, lóbulo medio y língula. Persisten los focos de relleno alveolar bibasales, de mayor magnitud. Foco de condensación en segmento posterior de lóbulo superior derecho, cavitado, sin cambios. No han aparecido nuevas lesiones cavitadas. Moderado derrame pleural derecho y leve a izquierda. Cardiomegalia sin cambios. Ha aumentado el derrame pericárdico siendo de moderada cuantía en la actualidad. Grandes vasos mediastínicos de calibre normal. Ateromatosis aórtica, sin cambios. No se observa linfonodos mediastinos aumentados de tamaño. Linfonodo supraclavicular izquierdo de hasta 9 mm de eje menor. Resalte cortical del tercio proximal del cuerpo esternal, que puede corresponder a fractura o a artefacto de movimiento. Resto sin variaciones significativas.

Impresión:
Neumonía multifocal, con mayor compromiso respecto a examen previo. Derrame pleural bilateral, moderado a derecha y leve a izquierda. Derrame pericárdico moderado, de mayor cuantía. Resto sin variaciones.